TOMOGRAFÍA COMPUTADA DE TÓRAX
DESCRIPCIÓN DE HALLAZGOS: Tráquea y bronquios de calibre normal, permeables. Secreciones bronquiales a izquierda. Leve dilatación bronquiolar en língula y lóbulos inferiores. Persiste nódulo sólido de 4 mm en segmento basal lateral del lóbulo inferior izquierdo, que no ha variado de tamaño. Cisura accesoria en lóbulo superior derecho, como variante la normalidad. No se han agregado lesiones nodulares pulmonares ni áreas de condensación. Superficie pleural lisa, sin derrame. Corazón de tamaño normal. Arteria pulmonar de calibre conservado. Aorta de calibre normal. Catéter de quimioterapia con extremo distal en la unión cavo atrial. No se identifica lesiones óseas destructivas. Cambios degenerativos de la columna dorsal.
IMPRESIÓN DIAGNÓSTICA: Pequeño nódulo en el lóbulo inferior izquierdo, de naturaleza indeterminada, estable.